TC de tórax

Descripción de hallazgos:
Árbol traqueo-bronquial principal permeable. Pulmones adecuadamente insuflados, sin imágenes de condensación. Se observan numerosos nódulillos calcificados en las bases pulmonares, algo más evidente en el lado derecho, de ubicación subpleural y algunos siguiendo los septos interlobulillares que impresiona corresponder a una osificación pulmonar dendriforme. Pequeño nódulo de 5 mm basal derecho, con algunas calcificaciones en su espesor. Algunas bandas parenquimatosa de aspecto cicatricial bibasal. Superficies pleurales y pericardio sin alteraciones. Corazón de tamaño normal. Ateromatosis coronaria calcificada. Grandes vasos mediastínicos de trayecto y calibre normales. Ateromatosis aortocoronaria y de troncos supraaórticos con áreas calcificadas. No se observan linfonodos mediastínicos aumentados de tamaño. Esqueleto torácico sin lesiones traumáticas ni infiltrativas evidentes.

Impresión diagnóstica:
Pequeño nódulo en el lóbulo inferior derecho, de aspecto indeterminado. Se sugiere controlar.